TC DE TÓRAX

HALLAZGOS:
Vía aérea central permeable. No se observan condensaciones. Pequeñas bronquiectasias cilíndricas en segmentos basal medial del lóbulo inferior derecho, lingular inferior y segmentos basales izquierdos. Pequeña atelectasia subsegmentaria en el segmento medial del LM y língula Persisten los dos nódulos poliédricos paracisurales en los segmentos basal anteromedial del LII, sin cambios. No se observan otros nódulos mayores de 3 mm. Corazón de tamaño normal. Pericardio sin alteraciones. Superficies pleurales sin alteraciones. Grandes vasos mediastínicos de calibre y trayecto normal. No se observan linfonodos mediastínicos aumentados de tamaño. Esqueleto torácico sin alteraciones.

IMPRESIÓN:
Bronquiectasias en lóbulos inferiores y língula. Resto del examen sin cambios.